TC de tórax
Hallazgos: Árbol traqueo bronquial principal permeable. Pulmones adecuadamente insuflados, sin imágenes categóricas de condensación. Nódulos pulmonares de 2 mm en el segmento anterior del lóbulo superior derecho y del segmento medial del lóbulo medio. No se identifican bronquiectasias ni enfisema pulmonar. No se identifica derrame pleural ni neumotórax. Tamaño cardiaco normal, sin evidencia de derrame pericardio. No se identifican linfonodos mediastínicos aumentados de tamaño.
Impresión: Examen sin hallazgos patológicos actuales, sin evidencia de enfisema ni enfermedad pulmonar intersticial. Nódulos pulmonares derechos de naturaleza probablemente benigna.